Informe de TC de tórax
Descripción de hallazgos: Aorta torácica de calibre y trayecto conservados en todos sus segmentos. No se identifican signos de disección ni hematomas intramurales. Tronco de la arteria pulmonar de 27 mm de diámetro. Corazón de tamaño normal. Linfonodos mediastínicos de tamaño normal. Superficies pleurales y pericardio sin alteraciones. Árbol traqueo-bronquial principal permeable. Atelectasias subsegmentarias en ambos lóbulos inferiores, sin imágenes de condensación ni nódulos. Esqueleto torácico sin lesiones. Quistes simples en el segmento hepático IV a, de 4 y 16 mm.
Impresión: Examen sin evidencias de patología aórtica torácica aguda. Atelectasias segmentarias bibasales. Quistes simples hepáticos.